DESCRIPCIÓN DE HALLAZGOS: Vía aérea principal traqueo permeable. Múltiples nódulos distribuidos al azar, en ambos campos pulmonares, que han aumentado de tamaño. A modo de ejemplo el mayor de ellas en lóbulo superior derecho que medía 8 mm, actualmente mide 17 mm (imagen 34). Otro de la base izquierda de 4 mm, mide 7 mm. Superficies pleurales y pericárdicas sin alteraciones. Corazón de tamaño normal. Grandes mediastínicos de calibre y trayecto normal. El tronco de la arteria pulmonar mide 23 mm y la aorta ascendente mide 29 mm. No se observa linfonodos mediastínicos, de más de 10 mm de diámetro. Esqueleto torácico sin lesiones destructivas.
IMPRESIÓN DIAGNÓSTICA: Múltiples nódulos pulmonares compatibles con metástasis que han aumentado su tamaño respecto a estudio previo.